INFORME DE TC DE TÓRAX

HALLAZGOS:
Tráquea y bronquios principales permeables. Pulmones sin condensación ni nódulos. Finas bandas atelectásicas subsegmentarias bibasales. Aorta permeable y de calibre normal. Discreta elongación del tronco arterial braquiocefálico. Corazón de tamaño normal. No se observan linfonodos mediastínicos aumentados de tamaño. No se observa neumotórax ni derrame pleural.

IMPRESIÓN:
Examen sin hallazgos de significado patológico.